TC DE TÓRAX

HALLAZGOS:
Árbol traqueo bronquial principal permeable. Enfisema paraseptal leve. No se observa focos de condensación o nódulos pulmonares. Superficies pleurales y pericardio sin alteraciones. Corazón de tamaño normal. Grandes vasos mediastínicos de trayecto y calibre normales, permeables. Linfonodos previamente descritos en examen previo en ubicación cervical baja y supraclavicular a izquierda han disminuido de tamaño, actualmente ninguno supera los 8 mm. No se observan linfonodos mediastínicos aumentados de tamaño. Esqueleto axial sin lesiones traumáticas o infiltrativas. Reservorio de quimioterapia en zona pectoral derecha, con catéter que ingresa por vena yugular y su extremo se ubica en vena cava superior. Clips en mama izquierda.

IMPRESIÓN:
Disminución de tamaño de linfonodos cervicales y supraclaviculares izquierdos.